HALLAZGOS: Vía aérea principal permeable. Tubo traqueal a 31 mm de la carina. Leve dilatación bronquial y bronquiolar en el lóbulo superior derecho, con algunas impactaciones mucosas. Secreciones en el lumen de los bronquios fuentes. Atelectasias bibasales, algo mayor a izquierda. No se observa condensaciones ni nódulos sospechosos. Pequeños nódulos calcificados pulmonares derechos, benignos. Algunas bandas parenquimatosas retráctiles de los lóbulos superiores, de aspecto residual. No se observa derrame pleural. Grandes vasos mediastínicos permeables y de calibre normal. Corazón de tamaño normal, no se observa derrame pericárdico. No se identifica adenopatías. Sonda enteral avanzada a abdomen. Catéter yugular derecho con extremo distal en vena cava superior. Pequeños nódulos tiroideos hipodensos. No se observa lesiones óseas destructivas.
IMPRESIÓN DIAGNÓSTICA: Atelectasias bilaterales. Bronquiectasias en lóbulo superior derecho. Pequeños nódulos tiroideos.